TC de tórax

Hallazgos:
Árbol traqueo-bronquial principal permeable. No se observan imágenes de condensación. Nódulo de 3 mm en el segmento basal lateral del lóbulo inferior derecho (Imagen 168). Superficies pleurales y pericardio sin alteraciones. Corazón de tamaño normal. Grandes vasos mediastínicos de trayecto y calibre normales. No se observan linfonodos mediastínicos aumentados de tamaño. Esqueleto torácico sin lesiones traumáticas ni infiltrativas. Focos de enostosis en cabeza humeral derecha.

Impresión:
Pequeño nódulo pulmonar derecho inespecífico.